INFORME DE TC DE TÓRAX

DESCRIPCIÓN DE HALLAZGOS:
Arbol traqueo-bronquial principal permeable. Cánula de traqueostomía bien posicionada. Paredes bronquiales engrosadas, con bronquiectasias cilíndricas y bronquiolectasias por tracción bilaterales, predominantemente derechas. Pulmones adecuadamente insuflados. Areas de vidrio esmerilado parchadas en ambos campos pulmonares, junto a zonas de retículo periférico, con respeto de los recesos costofrénicos y más compromiso de la región media y superior bilateralmente. No se observan imágenes de condensación ni nódulos mayores de 6 mm. No se observa derrame pleural. Leve cantidad de líquido pericárdico. Corazón de tamaño normal, con calcificaciones coronarias y en válvulas aortica sin variación respecto a estudio previo. Grandes vasos mediastínicos de configuración normal. Aorta elongada, con alcificaciones parietales. Calcificaciones de vasos supra-aórticos. Tronco de la arteria pulmonar de 34 mm. Hernia de Bochdaleck bilateral con protrusión de tejido adiposo, sin signos de complicación. No se observan adenopatías mediastínicas o hiliares. Acuñamiento de cuerpo vertebral de T4. Hernia hiatal, sin signos de complicación. Lesión renal parenquimatosa izquierda sin variación respecto a estudio del año 2009.

IMPRESIÓN:
Signos de enfermedad pulmonar difusa, compatible con fibrosis sin cambios al comparar con estudio previo. Dilatación de tronco principal de arteria pulmonar, de mayor calibre respecto a estudio anterior. Hernia hiatal sin signos de complicación. Ateromatosis aorto-coronaria. Fractura por aplastamiento del cuerpo vertebral de T4.